TC de tórax

Hallazgos:
Árbol traqueo-bronquial principal permeable. Pulmones sin imágenes de condensación. Persisten los pequeños nódulos subpleurales de hasta 4 mm, en el segmento ápico posterior del LSI (imagen 80), en el segmento posterior del LSD (imagen 111), y en el segmento lateral del lóbulo medio (imagen 156), sin cambios respecto a examen previo. Superficie pleural y pericárdica sin alteraciones. Corazón de tamaño normal. Grandes vasos mediastínicos de calibre y trayecto normales. Ateromatosis calcificada aórtica, vasos supra aórticos y coronarias. No se observan linfonodos mediastínicos aumentados de tamaño. Nódulo hipodenso tiroídeo derecho de 4 mm, sin cambios. Esqueleto torácico sin lesiones infiltrativas.

Impresión:
Control de nódulos subpleurales bilaterales, sin cambios.